Informe de TC de tórax

Hallazgos:
Examen limitado por artefacto de movimiento. Árbol traqueo-bronquial principal permeable, con tubo traqueal a 35 mm de la carina. Condensación comprometiendo segmento ápicoposterior y parte del segmento anterior del lóbulo superior izquierdo. Áreas con densidad en vidrio esmerilado en segmento basales posteriores. No se observa derrame pleural. Corazón de tamaño normal. Arteria pulmonar de calibre aumentado, hasta 34 mm a nivel del tronco, con algunas arterias segmentarias también de calibre aumentado. No se observan linfonodos mediastínicos aumentados de tamaño.

Impresión:
Condensación en lóbulo superior izquierdo, compatible con neumonia. Dado ubicación es poco probable etiología aspirativa. Áreas con densidad en vidrio esmerilado, inespecíficas. Arteria pulmonar de calibre aumentado lo que pudiera estar en el contexto de hipertensión pulmonar. Correlacionar con antecedentes clínicos